Tomografía computada de tórax
Hallazgos: Vía aérea central permeable. No se observan imágenes de condensación en el parénquima pulmonar. Nódulo pulmonar de lóbulo superior izquierdo de 3 mm sin cambios. No han aparecido nuevos nódulos pulmonares. No se observa derrame pleural ni neumotórax. Corazón de tamaño normal. Grandes vasos mediastínicos de trayecto y calibre conservado. Leve ateromatosis parcialmente calcificada aórtica. No se observa derrame pericárdico significativo. No se observan linfonodos mediastínicos aumentados de tamaño. Hernia de núcleo pulposo parcialmente calcificada protuida en espacio T10-T11 izquierdo.
Impresión: Nódulo pulmonar del lóbulo superior izquierdo sin cambios. Leve ateromatosis aórtica.